Tomografía computada de tórax
Descripción de hallazgos: Dilatación y extenso contenido sólido en el lumen de la vena cava inferior, con realce heterogéneo tras la administración de medio de contraste, que se extiende hasta la porción media del lumen de la aurícula derecha. No se observan defectos de llene sugerente de trombos en la circulación arterial pulmonar principal. Corazón de tamaño conservado. Aorta torácica permeable y de calibre conservado. Aumento de calibre de la vena ácigos. Linfonodos mediastínicos de tamaño normal. Vía aérea principal permeable. No se observan focos de condensación ni nódulos pulmonares mayores de 4 mm. No se observa derrame pleural.
Impresión: Extensa trombosis tumoral de vena cava inferior con extensión a aurícula derecha.